Hallazgos:
Vía aérea central principal permeable. No se identifican focos de condensación ni nódulos pulmonares sospechosos mayores de 3 mm. Corazón de tamaño normal. Pericardio fino, sin derrame. Superficies pleurales sin alteraciones. Grandes vasos mediastínicos de calibre y trayecto conservados. No se identifican adenopatías mediastínicas. Esqueleto torácico sin lesiones agresivas.

Impresión diagnóstica:
Estudio sin hallazgos patológicos.